TOMOGRAFÍA COMPUTADA DE TÓRAX

HALLAZGOS:
Vía aérea central permeable. No se observan focos de condensación. Nódulos poligonales subpleurales en el segmento apical del lóbulo superior derecho de 3 mm (imagen 60) y otro de 2 mm en la cisura mayor derecha (imagen 137), con características de linfonodos intrapulmonares. Superficies pleurales sin alteraciones. Corazón de tamaño normal. No se observa derrame pericárdico. Grandes vasos mediastínicos de trayecto y calibre conservado. No se observan adenopatías mediastínicas, hiliares ni axilares. No se observa lesiones óseas traumáticas ni destructivas.

IMPRESIÓN DIAGNÓSTICA:
Examen sin evidencia de lesión traumática torácica.